DESCRIPCIÓN DE HALLAZGOS: Árbol tráqueo bronquial principal permeable. Leve engrosamiento de las paredes bronquiales con algunas zonas de impactación mucosa aisladas, asociado a pequeños nódulos centrolobulillares y tenue enfisema centrolobulillar. No se observa imágenes de condensación. Nódulo pulmonar sólido, en la región central de segmentos basales del lóbulo inferior izquierdo, de 12 mm., sin cambios respectos a estudios previos (imagen 227). No han aparecido otras lesiones nodulares de aspecto sospechoso. No se observa derrame pleural. Pericardio sin alteraciones. Corazón de tamaño normal. Ateromatosis de arterias coronarias. Grandes vasos mediastínicos de calibre y trayecto normales. Calcificaciones parietales aórticas. Reservorio de quimioterapia con catéter con extremo distal en vena cava superior. No se identifica linfonodos mediastínicos mayores de 10 mm. Esqueleto torácico sin lesiones óseas de aspecto agresivo.
IMPRESIÓN: Nódulo pulmonar sólido del lóbulo inferior izquierdo sin cambios significativos respecto a estudios previos. Signos inflamatorios bronquiales y enfisema pulmonar. Ateromatosis aórtica y coronaria